TOMOGRAFÍA COMPUTADA DE TÓRAX
HALLAZGOS: Árbol tráqueo-bronquial principal permeable. Leve engrosamiento e irregularidad parietal traqueal difusa, asociado a pequeños nódulos que protruyen al lumen, con respeto de la posterior. Leve enfisema centrolobulillar. Atelectasias subsegmentarias bibasales y en lóbulo superior izquierdo. No se observa imágenes de condensación. Nódulo sólido en el segmento ápico-posterior del lóbulo superior izquierdo de 6 mm (imagen 60). Otros pequeños nódulos pulmonares de 3 mm de los lóbulos superiores (imágenes 89 y 102) y algunos pequeños nódulos calcificados. No se observa derrame pleural. No se observa linfonodos mediastínicos mayores de 10 mm. Grandes vasos supra-aórticos de trayecto y calibre normal. Arco aórtico y aorta descendente elongados, con placas parietales calcificadas. Tronco de la arteria pulmonar mide 30 mm. Corazón de tamaño normal. No se observa derrame pericárdico. Aumento difuso de tamaño de la glándula tiroides. En cortes de abdomen superior se identifica colecistolitiasis y calcificación de la pared vesicular.
IMPRESIÓN DIAGNÓSTICA: Los hallazgos descritos a nivel traqueal, asociado a la presencia de nódulos pulmonares, pueden estar en el contexto de vasculitis, del tipo granulomatosis con poliangeítis (enfermedad de Wegener). Ateromatosis aórtica. Bocio. Colecistolitiasis y vesícula en porcelana.